TC de tórax

Descripción de hallazgos:
Árbol tráqueo-bronquial principal permeable. Foco de condensación que compromete principalmente el segmento basal posterior y, en menor medida, los segmentos superior y basal lateral del lóbulo inferior derecho. Derrame pleural laminar derecho. Corazón de tamaño normal. Grandes vasos mediastínicos de trayecto y calibre normal. Linfonodos mediastínicos periesofágicos levemente aumentados de tamaño hasta 7 mm. Pequeña hernia diafragmática posterior izquierda con contenido adiposo.

Impresión diagnóstica:
Foco de condensación del lóbulo inferior derecho, posiblemente neumónico. Derrame pleural laminar derecho.